Informe de TC de tórax

Descripción de hallazgos:
Aorta torácica de calibre y trayecto conservados en todos sus segmentos, con múltiples placas ateromatosas calcificadas. No se observa flap de disección ni formaciones aneurismáticas. Ateromatosis cálcica coronaria. Tronco de la arteria pulmonar de 29mm de diámetro. Corazón de tamaño normal. Linfonodos mediastínicos de tamaño normal. No se observa derrame pleural ni pericárdico. Árbol traqueo-bronquial principal permeable. Pulmones adecuadamente insuflados, sin imágenes de condensación ni nódulos sospechosos. Bandas atelectásicas en base izquierda. Cambios degenerativos de columna dorsal, con prominentes osteofitos.

Impresión:
Ateromatosis cálcica aórtica y coronaria.